Descripción de hallazgos: Árbol traqueo bronquial principal permeable. Bronquiectasias, algunas con impactación mucosa, comprometiendo el lóbulo inferior derecho. Le enfisema. Atelectasia pasiva del lóbulo inferior derecho por elevación del hemidiafragma ipsi lateral. No observo nódulos ni masas pulmonares. Leve derrame pleural a derecha, asociado a un nódulo paravertebral aparente en espacio pleural, de 2.6 cm. El plano pleural izquierdo muestra varios engrosamientos nodulares, sin evidente derrame. A nivel de mediastino se demuestra una masa de 3.6 cm, en la región prevascular, por delante de la aorta ascendente y varias adenopatías en ubicación paratraqueal inferior, subcarinal y paracardíaca derecha, esta última es la de mayor tamaño, correspondiendo a un conglomerado de 4.4 cm. Adenopatía de 3 cm en la región supraclavicular izquierda. Esófago torácico parcialmente valorable, impresiona de características normales Aorta torácica con ateromatosis moderada parietal. Corazón de tamaño normal, engrosamiento del miocardio ventricular izquierdo, con aspecto de hipertrofia, gruesas calcificaciones del anillo valvular mitral. No observo derrame pericárdico.
Impresión: Leve derrame pleural derecho, con un nódulo sólido de aspecto neoplásico. Múltiples conglomerados de adenopatías prevasculares, mediastínicas y supraclavicular izquierda, conglomerado de adenopatías paracardíaco derecho. Leve enfisema.